INFORME DE TC DE TÓRAX

ANTECEDENTES:
Baja de peso en estudio.

HALLAZGOS:
Tráquea y bronquios permeables, de calibre conservado. Parénquima pulmonar sin focos de condensación ni nódulos sospechosos. Ascenso del hemidiafragma derecho. Adherencia pleural diafragmática derecha y bandas parenquimatosas lineales de aspecto cicatricial. No se observa derrame pleural. Grandes vasos del mediastino de trayecto y calibre conservado. Corazón de tamaño normal. Placas de calcio en la pared aórtica y arterias coronarias. No se observan linfonodos hiliares o mediastínicos aumentados de tamaño. No se observan adenopatías cervicales inferiores y/o axilares. Estructuras óseas sin lesiones.

IMPRESIÓN DIAGNÓSTICA:
Sin hallazgos sugerentes de enfermedad neoplásica del tórax. Aterosclerosis aórtica y coronaria.